Informe de TC de tórax

Hallazgos:
Vía aérea principal permeable. Nódulo subpleural calcificado de 5 mm en el segmento basal lateral del LII, benigno y sin cambios (imagen 225). No han aparecido nuevos nódulos. Pulmones sin imágenes de condensación. Corazón de tamaño normal. Pericardio fino. Grandes vasos mediastínicos de calibre y trayecto normales. No se observa linfonodos mediastínicos ni hiliares aumentados de tamaño. Imagen hipodensa en el lóbulo tiroideo izquierdo que impresiona corresponder a estructura vascular. No se observa lesiones traumáticas ni infiltrativas en el esqueleto torácico.

Impresión:
Nódulo pulmonar basal izquierdo, benigno.